Tomografía computada de tórax
Hallazgos: El extenso foco de condensación del segmento apicoposterior del lobulo superior izquierdo ha desaparecido, persistiendo solo un pequeño nódulo de 8 mm de diámetro en situación paraaótica. También ha desaparecido el foco de condensación del segmento superior del lóbulo inferior derecho. En el segmento apical del lobulo superior se observa un nódulo de 8 mm de diámetro con un tenue halo en vidrio esmerilado. En esa zona se observaba una zona focal de atenuación en vidrio esmerilado en la tomografía previa. El árbol traqueobronquial principal se observa permeable. Las estructuras vasculares mediastínicas no presentan alteraciones. Cámaras cardíacas de tamaño normal. Derrame pleural laminar en el seno costofrenico posterior izquierdo.